Hallazgos:
La masa del lóbulo superior izquierdo mide 5,1 x 3 cm. y no presenta cambios significativos. Las imágenes nodulares pequeñas pulmonares tampoco presentan variaciones. Signos de enfermedad pulmonar intersticial mayores en regiones basales. No se observa derrame pleural. Grandes vasos y corazón sin variaciones. Pericardio normal. Linfonodos hiliares y mediastínicos normales. Lesiones osteoblásticas escapular derecha y lítica de cuerpo vertebral D6 sin cambios.

Impresión:
Masa del lóbulo superior izquierdo sin cambios. Lesiones óseas sin variaciones. Signo de enfermedad pulmonar intersticial.